INFORME DE TC DE TÓRAX
DESCRIPCIÓN DE HALLAZGOS: En la base del cuello se observa una lesión lítica, destructiva y expansiva en cartílago tiroides con partes blandas asociado en el lado derecho que comprime el seno pririforme. También se observan lesiones expansivas con calcificaciones en la escápula derecha, costales bilaterales y cuerpo vertebral T4. Tráquea y bronquios permeables. Enfisema pulmonar centrolobulillar. Banda atelectásica basal izquierda. Superficies pleurales normales. Grandes vasos de trayecto y calibre conservado. Corazón aumentado de tamaño. Pericardio sin alteraciones. Linfonodos mediastínicos levemente aumentados de tamaño, el mayor de ellos en la ventana aortopulmonar de 14 mm de diámetro menor. Electrodos marcapasos con extremos en aurícula y ventrículo derecho.
IMPRESIÓN: Lesiones expansivas calcificadas óseas y en cartílago tiroides con aspecto de implantes secundarios. Adenopatías mediastínicas. Enfisema pulmonar.